Hallazgos: Tráquea y bronquios principales permeables y de calibre conservado. Opacidades de aspecto atelectásico basal posterior bilateral. No se observan focos de condensación ni derrame pleural. Grandes vasos de configuración y calibre conservado. Corazón de tamaño normal. No se observa derrame pericárdico. Linfonodos hiliares y mediastínicos de tamaño normal. Glándulas suprarrenales sin alteración. Linfonodos axilares aumentados de tamaño, con conservación de su hilio central normal. Linfonodos cervicales posteriores aumentados de tamaño, el mayor de ellos de 9 mm.
Impresión: Examen sin hallazgos de neumonía. Linfonodos axilares y cervicales aumentados de tamaño, probablemente reactivos.